Informe de TC de tórax

Hallazgos:
Vía aérea principal permeable. No se observa focos de condensación. Nódulos pulmonares sólidos bilaterales de distribución aleatoria, de distintos tamaños, en número mayor a 10, el mayor subpleural en el segmento apicoposterior de lóbulo superior izquierdo de 7 mm. No se observa derrame pleural. Grandes vasos mediastínicos permeables y de calibre normal. Corazón de tamaño normal, no se observa derrame pericárdico. Linfonodos mediastínicos de hasta 9 mm. Sin lesiones óseas de carácter agresivo.

Impresión diagnóstica:
Nódulos pulmonares bilaterales sugerentes de implantes secundarios.